Tomografía computada de tórax

Hallazgos:
Árbol traqueobronquial principal permeable. No se observa focos de condensación. Pequeño nódulo sólido del segmento apical del lóbulo superior derecho de 4 mm (imagen 71), sin cambios respecto a exámenes del 2018 y que era tenuemente visible en estudio del 2012, probablemente benigno. No han aparecido otros nódulos. Pequeños nódulos calcificados bilaterales, benignos. Bulla de 40 mm en la língula, sin variaciones. Superficies pleurales y pericardio sin alteraciones. Corazón de tamaño normal. Grandes vasos mediastínicos permeables y de calibre normal. Linfonodos mediastínicos de tamaño conservado. Glándula tiroides levemente aumentada de tamaño, con nódulo hipodenso de 5mm en lóbulo izquiedo. No se identifican lesiones óseas de aspecto infiltrativo.

Impresión:
Pequeño nódulo pulmonar del lóbulo superior derecho, sin cambios respecto a estudios del 2018 y que era tenuemente visible en tomografía del 2012, posiblemente benigno.